INFORME DE TC DE TÓRAX

ANTECEDENTES:
pre síncope en estudio.

HALLAZGOS:
Se obtuvo adecuada opacificación de la arteria pulmonar y sus ramas a este nivel segmentario las que demuestran calibre normal, contornos regulares, sin evidencias de tromboembolismo. Vía aérea permeable. Corazón de configuración normal. No se observa derrame pericárdico. Calcificaciones coronarias y aórticas. No hay adenopatías hiliares ni mediastínicas. Foco de condensación nodular en el segmento basal posterior del lóbulo inferior derecho con pequeña cavitación central. Foco de relleno alveolar peribronquiolar sub pleural en el segmento posterior del lóbulo superior derecho. No se observa derrame pleural ni neumotórax. Compromiso degenerativo de la columna dorsal.

IMPRESIÓN:
Examen sin evidencias de tromboembolismo pulmonar. Focos de relleno alveolar en pulmón derecho, en el lóbulo inferior con pequeña cavitación central, de probable etiología inflamatoria infecciosa. Calcificaciones coronarias y aórticas.